Informe de TC de tórax

Hallazgos:
Examen limitado técnicamente por artefactos de movimiento respiratorio e insuflación. Árbol bronquial principal permeable. Secreciones en el lumen de la tráquea. No se observa focos de condensación. No se observa nódulos sospechosos. Engrosamiento del intersticio axial y septal bilateral asociado a algunas opacidades en vidrio esmerilado. Leve derrame pleural bilateral asociado a atelectasias en los lóbulos inferiores. Corazón de tamaño conservado. Ateromatosis cálcica de arterias coronarias. Grandes vasos mediastínicos de calibre conservado. Ateromatosis de la aorta. Catéter venoso yugular derecho con extremo distal en la vena cava superior. No se observa linfonodos mediastínicos aumentados de tamaño. Acuñamiento anterior de los cuerpos vertebrales T12 y L1, con adecuado alineamiento del muro posterior. Discopatias degenerativas multisegmentarias. Nódulo tiroideo derecho de 8 mm. Leve aumento de densidad del tejido adiposo subcutáneo de la pared torácica, sugerente de edema.

Impresión:
Leve derrame pleural bilateral asociado a atelectasias bibasales. Algunos signos de edema intersticial. Ateromatosis de arterias coronarias y aortica.